Tomografía computada de tórax

Hallazgos:
Árbol traqueo-bronquial principal permeable. No se observan imágenes de condensación ni nódulos sospechosos. Superficies pleurales y pericardio sin alteraciones. Cardiomegalia dependiente de las cavidades izquierdas. Calcificaciones gruesas en el anillo mitral. Arteria pulmonar levemente dilatada mide hasta 32 mm. Aorta de trayecto y calibre normal con calcificaciones parietales en el cayado y la raíz. Mínima calcificaciones en la porción tubular de la aorta ascendente. Placas cálcicas en arterias coronarias. No se observan linfonodos mediastínicos aumentados de tamaño. Esqueleto torácico sin lesiones traumáticas ni infiltrativas evidentes.

Impresión diagnóstica:
Cardiomegalia dependiente de las cavidades izquierdas y leve dilatación de la arteria pulmonar. Ateromatosis calcica de arterias coronarias y aorta.